DESCRIPCIÓN DE HALLAZGOS: Árbol traqueo-bronquial principal permeable. Pulmones adecuadamente insuflados, sin imágenes de condensación ni nódulos. Pequeñas y muy tenues áreas de densidad en vidrio esmerilado periféricas posteriores en ambos lóbulos inferiores. Superficies pleurales y pericardio sin alteraciones. Corazón de tamaño normal. Grandes vasos mediastínicos de trayecto y calibre normales. No se observan linfonodos mediastínicos aumentados de tamaño. Esqueleto torácico sin lesiones.
IMPRESIÓN DIAGNÓSTICA: Pequeños y tenues focos de vidrio esmerilado en lobulos inferiores, posiblemente residuos de neumonía COVID-19.